Tomografía computada de tórax
Hallazgos: Corazón aumentado de tamaño, sin derrame , engrosamiento ni calcificación del plano pericárdico. El plano adiposo retroesternal se ve conservado, si bien la pared libre del VD y su tracto de salida lo contactan ampliamente. Árbol traqueobronquial principal de calibre conservado y permeable. Existen algunas calcificaciones parietales a nivel de bronquios segmentarios derechos. No se identifican imágenes de condensación o masas pulmonares. Existe una extensa calcificación que compromete la pleura parietal derecha que se asocia a algunas pequeñas imágenes de bronquioloectasias. No se observa derrame pleural ni neumotórax. Aorta torácica, tronco de arteria pulmonar y troncos arteriales supraaórticos de calibre normales. Finas calcificaciones de la válvula aórtica y ambas arterias coronarias, y de aorta ascendente proximal, no hay calcificación del arco ni aorta descendente. No se identifican adenopatías mediastínicas.
Impresión: Extensas calcificaciones pleurales derechas. Calcificación leve de válvula aórtica y acentuada de arterias coronarias. Cardiomegalia.